Tomografía computada de tórax
HALLAZGOS: Árbol traqueobronquial principal permeable. Los numerosos nódulos sólidos bilaterales de distribución al azar descritos en examen previo, no presentan variaciones significativas. Septos interlobulillares engrosados en la base pulmonar derecha. Adenopatías mediastínicas bilaterales, algunas calcificadas, en los grupos paratraqueales superiores e inferiores, paracardiacos, subaórticos, subcarinales, paraesofágicos, retrocrurales, paravertebrales y de las cadenas mamarias internas, no presentan cambios significativos. Placas pleurales bilaterales calcificadas apicales, en pared torácica posterolateral izquierda y diafragmáticas, sin cambios. Vértices pulmonares con cambios parenquimatosos de aspecto ciatricial. Corazón de tamaño normal. Leve derrame pericardico, de similar cuantía. Dilatación de la aorta ascendente, que mide hasta 43 mm, con placas calcificadas parietales en todo su trayecto y en origen de los vasos supra-aórticos y arterias coronarias. No se aprecian lesiones traumáticas o destructivas en el esqueleto torácico.
Impresión: Nódulos pulmonares bilaterales y adenopatias mediastinicas estables en tamaño Placas pleurales bilaterales compatibles con enfermedad pleural por Asbesto. Derrame pericárdico leve, similar a estudio anterior. Ateromatosis aórtica y de vasos coronarios.